Hallazgos: Árbol traqueo-bronquial principal permeable, con leve engrosamiento bronquial difuso y calcificaciones parietales. Pulmones sin imágenes de condensación. Pequeños nódulos calcificados en lóbulos superiores, benignos. No se identifica nódulos pulmonares sospechosos. Superficies pleurales y pericardio sin alteraciones. Corazón de tamaño normal. Grandes vasos mediastínicos de trayecto y calibre normales. No se observa linfonodos mediastínicos aumentados de tamaño. Esqueleto torácico sin lesiones.
Impresión diagnóstica: Sin hallazgos significativos.